Tomografía computada de tórax

Descripción de hallazgos:
Adecuado contraste de la arteria pulmonar y sus ramas, no se observaron defectos de llenado que sugieran trombos. Tronco de la arteria pulmonar de calibre normal, mide 28 mm. Corazón de tamaño normal. No se observa derrame pericárdico. Calcificaciones en arterias coronarias. Aorta torácica permeable y de calibre normal, con calcificaciones parietales, así como en los troncos supraaórticos. No se observa derrame pleural, tampoco adenopatías. Vía aérea principal permeable. Bandas atelectásicas en el lóbulo medio y lóbulos inferiores. No se observa focos de condensación ni nódulos pulmonares de carácter sospechoso. Alteración difusa de la densidad ósea, posiblemente en contexto de enfermedad de base, no se observa fracturas. Hepatoesplenomegalia.

Impresión:
Sin evidencias de tromboembolismo pulmonar. Ateromatosis aortocoronaria.